TC de tórax

Hallazgos:
Vía aérea principal permeable y de calibre normal. No se observa focos de condensación. El nódulo del segmento anterior del lóbulo superior derecho sólido que contacta la pleura mediastínica de 8 mm no ha variado significativamente de tamaño (178). Tampoco muestra cambios nódulo sólido basal anteromedial del lóbulo inferior izquierdo 4 mm (220). Pequeños nódulos cisurales derechos con aspecto de linfonodos intrapulmonares y pequeño nódulo calcificado en el lóbulo superior izquierdo, benigno. Leve enfisema pulmonar paraseptal y centrolobulillar. No se observa derrame pleural. Grandes vasos mediastínicos de calibre normal, con calcificaciones parietales en la aorta. Corazón de tamaño normal. Leve derrame pericárdico. No se observaron adenopatías. Linfonodo mediastínico derecho calcificado. Foco de esclerosis en el aspecto posterior del cuerpo vertebral D3, inespecífico y sin cambios.

Impresión diagnóstica:
Estabilidad de tamaño de los nódulos pulmonares bilaterales. Leve derrame pericárdico. Ateromatosis aórtica. Leve enfisema pulmonar.